Tomografía computada de tórax

Descripción de hallazgos:
Artefacto por movimiento respiratorio. Árbol traqueo-bronquial principal permeable, con algunas secreciones en los bronquios fuentes. Pequeño nódulo pulmonar de 4 mm de diámetro en el segmento basal lateral del lóbulo inferior izquierdo. No se observa nódulos de morfología sospechosa. Derrame pleural leve bilateral, asociado a atelectasias segmentarias de lóbulos inferiores. Corazón de tamaño normal. Calcificaciones en arterias coronarias. No se observa derrame pericárdico. Grandes vasos mediastínicos permeables. Saliente de perfil sacular de aproximadamente 7 mm de profundidad en el borde inferior del arco aórtico, con algunas placas de ateroma de superficie irregular. Placas de ateroma calcificadas parietales aórticas. También hay placas de ateroma en el origen de los troncos supraaórticos. No se observa linfonodos mediastínicos mayores a 10 mm. Catéter yugular derecho con extremo distal en vena cava superior. Sonda enteral con extremo distal en cámara gástrica. No se observan lesiones óseas traumáticas ni infiltrativas en esqueleto torácico.

Impresión:
Derrame pleural bilateral leve. Ateromatosis aortocoronaria, con pequeño aneurisma sacular del arco aórtico.